DESCRIPCIÓN DE HALLAZGOS: En este estudio no dirigido se identifican defectos de llene central de ramas de la arteria pulmonar para los segmentos basales posteriores y subsegmentarios en forma bilateral. Árbol traqueobronquial permeable, con leve engrosamiento bronquial . Pulmones sin imágenes de condensación. Granulomas calcificados bilaterales. Persiste el patrón de atenuación inhomogénea del parénquima de pulmonar. Numerosos pequeños nódulos sólidos bilaterales, que no han variado significativamente de tamaño ni en número. A modo ejemplo, los de mayor tamaño se ubican en el lóbulo medio (imagen 185 y 167) y en el LID (imagen 218) sin cambios. Granulomas calcificados bilaterales, sin cambios. Bandas atelectásicas bilaterales. Quiste aéreo y de pared fina de 15 mm en el LSI sin cambios. Superficies pleurales y pericárdicas sin alteraciones. Corazón de tamaño normal. Relación VD/VI < 1. Calcificaciones coronarias. Tronco de la arteria pulmonar aumentado de calibre, mide 38 mm de diámetro, sin variación. Aorta torácica de calibre conservado, con placas de ateromatosis en el arco y en aorta descendente. No se observan linfonodos mediastínicos aumentados de tamaño. No se aprecian lesiones destructivas en el esqueleto torácico. Reservorio de quimioterapia en región pectoral derecha, con catéter con extremo distal en vena cava superior.
IMPRESIÓN: Tromboembolismo pulmonar segmentario bilateral de aspecto reciente, sin signos de sobrecarga del ventrículo derecho. Nódulos pulmonares indeterminados, estables. Dilatación del tronco de la arteria pulmonar, que puede reflejar hipertensión pulmonar. Ateromatosis aórtica y coronaria.